Hallazgos:
Vía aérea principal permeable. Engrosamiento septal difuso extenso liso conocido, con áreas de vidrio esmerilado que constituyen un patrón en "empedrado", en contexto de enfermedad de base, al que se ha agregado engrosamiento del intersticio axial y opacidades en vidrio esmerilado perihiliares. Focos de relleno alveolar en los segmentos basales posterior y lateral de los lóbulos inferiores y, en menor medida, en los segmentos superiores de dichos lóbulos, de densidad heterogénea y distribución parcheada, asociado a vidrio esmerilado. Leve derrame pleural derecho. No se observa neumotórax. Nódulos calcificados bilaterales, benignos y sin cambios. Corazón de tamaño normal. Grandes vasos mediastínicos permeables y de calibre normal. Leve dilatación de arterias bronquiales desde la aorta descendente proximal hasta 2,4 mm. No se observa adenopatías mediastínicas, hiliares ni axilares. Esqueleto torácico sin lesiones infiltrativas. Catéter yugular derecho con extremo distal en vena cava superior.

Impresión:
Focos de relleno alveolar bibasales, que pueden ser de origen aspirativo. Signos de edema pulmonar. Leve derrame pleural derecho. Leve dilatación de arterias bronquiales. Resto sin cambios significativos.